TC de tórax

Hallazgos:
Aorta torácica de calibre y trayecto conservados en todos sus segmentos, sin evidencia de flaps de disección ni aneurismas. Grandes vasos mediastínicos de calibre normal. Origen común del tronco arterial braquiocefálico y de la arteria carótida común derecha como variante de la normalidad. No se observan defectos de llene en el árbol arterial pulmonar compatibles con trombos en este examen no dirigido. Tronco de la arteria pulmonar de 19 mm de diámetro. Cámaras cardiacas de tamaño conservado, con relación VD/VI < 1. No se observan linfonodos mediastínicos aumentados de tamaño. Superficies pleurales y pericardio sin alteraciones. Árbol traqueo-bronquial principal permeable. No se identifican imágenes de condensación ni nódulos sospechosos. Fenómenos de hipoventilación bibasales. Esqueleto torácico sin lesiones traumáticas ni de aspecto agresivo.

Impresión:
Examen sin hallazgos de significado patológico.